Descripción de hallazgos: Árbol traqueo bronquial principal permeable. No se observan imágenes de condensación. Pequeños nódulos calcificados de 2 mm pulmonares derechos (imágenes 25 y 55), benignos. No se observan nódulos sospechosos, Atelectasias bibasales, LM y língula. Derrame pleural laminar bilateral, asociado a áreas de engrosamiento pleural liso con imágenes hiperdensas en su espesor, posiblemente cambios post pleurodesis. Pericardio sin alteraciones. Corazón de tamaño normal. Calcificaciones coronarias. Grandes vasos mediastínicos de trayecto y calibre normales. Calcificación parietal de arco aórtico y aorta descendente Linfonodos cervicales inferiores, prevasculares, paratraqueales superiores e inferiores derechos, subcarinales, paraesofágicos, retrocrurales derechos, paracardíacos e hiliares bilaterales aumentados de tamaño hasta 27 mm a nivel cervical inferior derecho. Esqueleto torácico sin lesiones traumáticas ni infiltrativas evidentes. Ancla en el húmero derecho. Pequeño nódulo hipodenso tiroideo izquierdo.
Impresión: Adenopatías cervicales inferiores, mediastínicas e hiliares bilaterales. Derrame pleural laminar bilateral. Ateromatosis aórtica y coronaria.